Tomografía computada de tórax
Hallazgos: Árbol tráqueo-bronquial principal permeable. Grandes vasos mediastínicos de trayecto y calibre normal. Pulmones bien insuflados, sin sombras de condensación . Nódulo de 4 mm en el segmento basal lateral del lobulo inferior izquierdo. No se observa derrame pleural. No se observa linfonodos mediastínicos aumentados de tamaño. Corazón de tamaño normal. Esófago distendido con líquido.
Impresión: Pequeño nódulo de naturaleza indeterminada en el lobulo inferior izquierdo.